TC DE TÓRAX

DESCRIPCIÓN DE HALLAZGOS:
Árbol traqueo-bronquial principal permeable. Escasas secreciones en bronquio fuente izquierdo. No se observa focos de condensación. Tenues opacidades en vidrio esmerilado en segmento basal posterior del lóbulo inferior derecho, asociado a leve engrosamiento bronquial. Nódulo sólido pulmonar de 12 mm en el segmento basal lateral del lóbulo inferior derecho (imagen 182). Otro nódulo sólido de 6 mm en el segmento basal posterior del lóbulo inferior izquierdo (imagen 220). No se identifica otros nódulos mayores de 5 mm. Bandas atelectásicas subsegmentarias en ambos lóbulos inferiores y língula No se observa derrame pleural. Pericardio sin alteraciones. Corazón de tamaño normal. Calcificaciones en vasos coronarios izquierdos. Grandes vasos mediastínicos de calibre y trayecto normales. No se observa linfonodos mediastínicos ni axilares aumentados de tamaño. Pequeña lesión esclerótica 7º arco costal posterior izquierdo, de aspecto no agresivo. Resto del esqueleto torácico sin lesiones destructivas evidentes. En los cortes del hemiabdomen superior se observa un cálculo calcificado de 9 mm en la vesícula.

IMPRESIÓN:
Opacidades en vidrio esmerilado en lóbulo inferior derecho, de posible origen inflamatorio infeccioso. Nódulos pulmonares bilaterales, de naturaleza indeterminada. Se sugiere controlar. Ateromatosis coronaria. Colecistolitiasis.